TC de tórax

Descripción de hallazgos:
Tráquea y bronquio fuente izquierdo permeables. Engrosamiento bronquial difuso y algunas secreciones traqueobronquiales. Lesión masiforme de localización central en relación al hilio pulmonar izquierdo, de bordes irregulares y realce heterogéneo, que se extiende hacia la periferia pulmonar comprometiendo las estructuras peribroncovasculares de la língula y del lóbulo superior izquierdo. La lesión descrita amputa el bronquio fuente izquierdo previo a su división determinando atelectasias post obstructivas. Amputa la vena pulmonar superior izquierda, contacta la arteria pulmonar izquierda y engloba sus ramas lobares sin ocluirlas. Moderado engrosamiento de paredes bronquiales y septal irregular adyacente a la lesión principal. Adenopatías en hilio izquierdo que se confunden con la lesión descrita y adenopatías hiliares derechas. Adenopatías prevasculares, paratraqueales inferiores bilaterales, subaórticas y subcarinales. Retículo subpleural de predominio en lóbulo inferior derecho asociado a opacidades en vidrio esmerilado, bronquiectasias y bronquiolectasias por tracción. Posible panal en base pulmonar izquierda. Moderado enfisema paraseptal y centrolobulillar. Moderado derrame pleural izquierdo con signos de loculación. Asocia la presencia de engrosamiento pleural ipsilateral. Engrosamiento nodular en el aspecto posteromedial del hemidiafragma derecho. Atelectasia parcial del lóbulo inferior izquierdo con ascenso del hemidiafragma. No se identifica derrame pericárdico. Corazón de tamaño conservado, con signos de dilatación e hipertrofia ventricular derecha. Extensas calcificaciones en vasos coronarios. Tronco de la arteria pulmonar mide 29 mm. Placas ateromatosas hipodensas parcialmente calcificada en aorta y vasos supraaórticos. Fractura con hundimiento de la plataforma superior del cuerpo vertebral de T5. Nódulo suprarrenal derecho de 29 mm, con densidad de 65 UH y una calcificación puntiforme, de naturaleza indeterminada.

Impresión:
Masa hiliar izquierda de aspecto neoplásico con compromiso de las estructuras peribroncovasculares según lo descrito. Adenopatías mediastínicas e hiliares bilaterales, engrosamiento septal irregular adyacente y engrosamiento pleural, posiblemente en contexto de diseminación secundaria. Signos de enfermedad pulmonar intersticial, con elementos de fibrosis. Enfisema pulmonar. Moderado derrame pleural izquierdo con signos de loculación. Ateromatosis aortocoronaria y de vasos supraaórticos. Signos de sobrecarga ventricular derecha. Nódulo suprarrenal derecho de naturaleza indeterminada.